Descripción de hallazgos:
Árbol traqueo- bronquial principal permeable. No se observan focos de condensación. Opacidad lineal subpleural inferior a 2 mm en segmento anterior del lóbulo superior derecho (imagen 51) de aspecto benigno. Nódulos calcificados de 3 mm en los lóbulos superiores, benignos. Superficies pleurales y pericardio sin alteraciones. Corazón de tamaño normal. Ateromatosis cálcica de arterias coronarias. Grandes vasos mediastínicos de trayecto y calibre normales. Ateromatosis cálcica en el arco aórtico y aorta descendente. No se observan adenopatías mediastínicas. Linfonodos mediastínicos calcificados de hasta 6 mm. Esqueleto torácico sin lesiones traumáticas ni destructivas. Marcapasos en la región pectoral izquierda, con electrodos continuos y extremos distales en aurícula y ventrículo derechos. Nódulo hipodenso tiroideo derecho de 9 mm.

Impresión diagnóstica:
Sin evidencia de diseminación torácica de primario conocido. Ateromatosis aortocoronaria. Nódulo tiroideo derecho.